Informe de TC de tórax

Descripción de hallazgos:
Árbol traqueo-bronquial principal permeable. Pulmones adecuadamente insuflados, sin imágenes de condensación, ni nódulos mayores de 3 mm. Superficies pleurales y pericardio sin alteraciones. Corazón de tamaño normal. Calcificaciones en válvula aortica, cayado aórtico, aorta descendente y arteria circunfleja. Masa en el mediastino medio de 49 x 53 x 73 mm en su diámetros principales, con densidad de partes blandas y presencia de calcificaciones. No se identifican estructuras quísticas en la masa. La masa es supra aórtica, desplaza hacia lateral-derecho el tronco braquiocefálico, y hacia lateral-izquierdo la tráquea y el esófago, sin infiltrar ninguna de las estructuras señaladas. La masa hacia superior impresiona contactar al lóbulo tiroideo derecho. Grandes vasos mediastínicos de calibre normales. No se observan linfonodos mediastínicos aumentados de tamaño. Esqueleto torácico sin lesiones traumáticas ni infiltrativas evidentes.

Impresión:
Masa del mediastino medio a derecha, de origen tiroideo. Valvulopatía aórtica. Aterosclerosis aórtica y coronaria.